Descripción de hallazgos: Tráquea y bronquios principales permeables. Signos de una lobectomía inferior izquierda. En el parénquima pulmonar no se observan nódulos sólidos, hay múltiples opacidades tenues en vidrio esmerilado de distribución peribronquial que predominan en ambos lóbulos inferiores, no evidentes en estudio previo. Bandas parenquimatosas densas de aspecto cicatricial en el lóbulo inferior izquierdo. Ya no es evidente el derrame pleural descrito en examen previo. No observo adenopatías mediastínicas. Estructuras vasculares mediastínicas de calibre normal. No observo alteraciones del esqueleto visible.
Impresión: Control de Ca pulmonar tratado. Tenues opacidades en vidrio esmerilado, pudieran ser de origen infeccioso.